Informe de TC de tórax

Hallazgos:
Tubo traqueal a 5 cm de la carina. Vía aérea principal permeable. Secreciones mucosas espesas en bronquio fuente izquierdo. Sonda enteral con extremo distal en antro gástrico. Atelectasias de los segmentos basales posterior y lateral de los lóbulos inferiores. A derecha asociado a pequeños focos de relleno alveolar y vidrio esmerilado. Lesión redondeada cistoídea de 9 mm de diámetro, de pared definida, ubicada en el segmento apico-posterior del LSI, sin alteraciones del parénquima circundante, no presente en examen previo. No se observa nódulos pulmonares sospechosos. Discreto derrame pleural bilateral de mayor cuantía a derecha. Silueta cardíaca de tamaño normal. Grandes vasos mediastínicos de trayecto y calibre normal, el tronco de la arteria pulmonar mide 27 mm. Catéter yugular derecho con extremo distal en la VCS. No se observa lesiones óseas traumáticas ni destructivas. En imágenes de abdomen superior se observa una lesión focal hepática hipervascular de 20 mm de diámetro en el segmento II, dilataciones focales de la vía biliar intrahepática y leve cantidad de líquido libre peritoneal perihepático y periesplénico.

Impresión:
Atelectasias de ambos LI, con pequeñas áreas de vidrio esmerilado y relleno alveolar a derecha, que pueden ser de origen inflamatorio. Imagen cistoidea en el segmento ápico-posterior del LSI, inespecífica, puede corresponder a dilatación bronquial focal. Derrame pleural laminar bilateral.